TC DE TÓRAX

DESCRIPCIÓN DE HALLAZGOS:
Árbol traqueobronquial principal permeable. Grandes vasos mediastínicos de trayecto y calibre normal. Nódulos pulmonares en los segmentos basal anteromedial, que mide 1 cm de diámetro y 479 mm3 de volumen y lingular izquierdo mide 5 cm de diámetro y 47.5 mm3 de volumen, sin variación respecto a TC previa. Se identifica además pequeño nódulo subpleural de 5 mm en el lóbulo medio y nódulo de 1 mm en el segmento apicoposterior del lóbulo superior izquierdo, ya presentes en examen previo y sin variaciones en este control. No se observa derrame pleural. No se observa linfonodos mediastínicos aumentados de tamaño. Corazón de tamaño normal.

IMPRESIÓN:
Control de nódulos pulmonares sin variaciones respecto a TC previa.